TC DE TÓRAX
DESCRIPCIÓN DE HALLAZGOS: Tráquea y bronquios principales permeables. No se observa imágenes de condensación. Nódulo pulmonar sólido de 8 mm en el segmento anterior del lóbulo superior derecho (imagen 141). Pequeños nódulos de 2 mm bilaterales (4). Dos pequeños nódulos subsólidos en el segmento apical del lóbulo superior derecho (imágenes 70 y 83) de 3 mm. Pequeños nódulos calcificados, benignos. Grandes vasos mediastínicos de calibre y trayecto normales. Pericardio sin alteraciones. No se observa derrame pleural. No se observa linfonodos mediastínicos mayores de 10 mm. Linfonodos axilares izquierdos calcificados. Glándula tiroides no visualizada. Esqueleto torácico sin lesiones de aspecto infiltrativo evidentes. Nódulo con densidad de tejido adiposo en el músculo subescapular derecho, de 23 x 24 x 52 mm.
IMPRESIÓN: Nódulos pulmonares bilaterales, el de mayor tamaño en el lóbulo superior derecho, de naturaleza indeterminada. Lesión de estirpe lipomatosa subescapular derecha, posiblemente lipoma.